Tomografía computada de tórax

Descripción de hallazgos:
Los nódulos pulmonar visualizados previamente permanecen sin variaciones significativas. Un nódulo en el lóbulo inferior izquierdo (imagen 88) presenta un diámetro discretamente mayor y no estaba presente en Julio del 2015, actualmente mide 3 mm. Árbol tráqueo-bronquial principal permeable con algunas secreciones endoluminales y calcificaciones en su pared, sin cambios respecto a estudio previo. Bronquiectasias del segmento apical del LSD sin cambios respecto a examen previo. Quiste enfisematoso de 5 mm de diametro en el LSD, sin cambios. Opacidades reticulares pulmonares bilaterales periféricas de predominio en la base izquierda, sin cambios respecto a examen previo. No se observa derrame pleural ni pericárdico. Discreta irregularidad de la superficie pleural, sin cambios. Corazón de tamaño normal. Grandes vasos mediastínicos de trayecto y calibre normal. Escasas calcificaciones parietales aórticas y coronarias, sin cambios. Linfonodos cervicales inferiores derechos, mediastínicos e hiliares aumentados de tamaño, sin cambio significativos Esqueleto torácico sin lesiones traumáticas ni infiltrativas evidentes. Resto sin cambios.

Impresión:
Control Ca de colon etapa IV. Leve aumento de tamaño de nódulo pulmonar en el LII, Nódulos pulmonares descritos previamente sin cambios de tamaño. Resto del examen sin cambios,